Hallazgos:
Tráquea y bronquios principales permeables. Tubo endotraqueal con extremo a 37 mm de la carina. Atelectasia del LII y de gran parte del lóbulo inferior derecho. Leve menor cuantía del derrame pleural bilateral, persistiendo predominio izquierdo. No han aparecido focos de condensación ni nódulos sospechosos. Tampoco se evidencia neumotórax ni derrame pericárdico. Corazón y grandes vasos mediastínicos sin cambios significativos. La arteria pulmonar persiste aumentada de calibre, mide 32 mm. Las adenopatías paracardíaca derecha y de la cadena mamaria derecha han disminuido de tamaño. No se identifica lesiones óseas destructivas. Sonda enteral y catéter yugular derecho, sin desplazamiento significativo.

Impresión diagnóstica:
Atelectasia de lóbulos inferiores. Derrame pleural bilateral, de leve menor cuantía. Dilatación del tronco de la arteria pulmonar.